TC DE TÓRAX

HALLAZGOS:
Árbol traqueobronquial principal permeable. No se identifica focos de condensación ni nódulos pulmonares de aspecto sospechoso, tampoco signos de enfermedad pulmonar intersticial. Leve enfisema centrolobulillar, sin cambios con respecto estudio previo. Ha desaparecido el derrame pleural bilateral y ha disminuido significativamente de tamaño una opacidad alveolar peribronquial en el segmento apical del lóbulo superior derecho. Grandes vasos mediastínicos de calibre normal. Calcificaciones parietales en aorta, de vasos supraaórticos y coronarias. Corazón de tamaño normal. No se observa derrame pericárdico. No se observa adenopatías mediastínicas. No se identifican lesiones óseas de aspecto agresivo. Fracturas del 4º al 7º arco costales anteriores izquierdos, con signos de consolidación en evolución, no desplazadas. Pequeños nódulos hipodensos tiroideos derechos.

IMPRESIÓN DIAGNÓSTICA:
Fracturas costales izquierdas, no desplazadas. Leve enfisema centrolobulillar. Ateromatosis de aorta, vasos supraaórticos y coronarias. Pequeños nódulos tiroideos.